TOMOGRAFÍA COMPUTADA DE TÓRAX
DESCRIPCIÓN DE HALLAZGOS: Tráquea y bronquios permeables. Parénquima pulmonar sin imágenes de condensación ni signos enfermedad intersticial. No se identifican nódulos sospechosos. Superficies pleurales normales, sin engrosamientos o derrame. Aorta torácica y arteria pulmonar de calibre conservado. Corazón de tamaño normal. Grandes vasos mediastínicos de trayecto y calibre conservado. La relación arteria pulmonar / aorta es menor de 1. No se observan adenopatías hiliares o mediastínicas.
IMPRESIÓN: Examen sin hallazgos sugerentes de enfermedad pulmonar difusa.